Informe de TC de tórax

Hallazgos:
Tráquea y bronquios principales permeables. Evaluación del parénquima pulmonar muy limitado por artefactos de movimiento respiratorio, en estas condiciones impresiona como aumento parcheado de la densidad en vidrio esmerilado, algunas densidades centrolobulillares, mal delimitadas, y escasas opacidades en árbol en brote, algunas con densidad cálcica en el lóbulo inferior izquierdo. No observo nódulos o masas pulmonares, no observo derrame pleural ni derrame pericárdico. Aorta torácica moderadamente cálcica a nivel del arco. Arteria pulmonar de calibre aumentado. Corazón de tamaño normal. Aumento difuso del tamaño de la glándula tiroides, de aspecto multinodular.

Impresión:
Alteración pulmonar difusa, cuyo patrón no es específico, podría representar una alteración vinculada a exposición a humo de tabaco, colagenopatías, entre otras. Ateromatosis cálcica de la aorta torácica. Signos de hipertensión pulmonar. Bocio difuso nodular.